INFORME DE TC DE TÓRAX

HALLAZGOS:
Árbol tráqueo-bronquial principal permeable. Fina reticulación subpleural bibasal que no revierte al adquirir en posición prono asociado a escasas bronquiolectasias . No se observan imágenes de condensación . Pequeña placa pleural posterosuperior izquierda, no calcificada. No se observa derrame pleural. No se observan linfonodos mediastínicos aumentados de tamaño. Grandes vasos mediastínicos de trayecto y calibre normal. Corazón de tamaño normal. Esqueleto torácico sin evidencias de lesiones óseas traumáticas ni destructivas. Imagen nodular con densidad partes blandas en cuadrantes superiores de la mama izquierda.

IMPRESIÓN:
Alteración pulmonar intersticial de escasa extensión, sin caracteres de especificidad. Lesión nodular de mama izquierda.